Informe de TC de tórax

Hallazgos:
Leve dilatación de la raíz aórtica y de la porción proximal de la aorta tubular. A distal, el calibre se normaliza, no identificándose otras zonas de dilatación aneurismática ni de estenosis en los restantes segmentos de la aorta torácica. Medidas de la aorta: Segmento Medida (mm) Anillo valvular aórtico 24 Porción sinusal 42 Unión sino-tubular 36 Aorta ascendente proximal 42 Aorta ascendente distal 38 Arco aórtico transverso 35 Arco aórtico distal 32 Istmo 30 Aorta descendente 29 Tronco de la arteria pulmonar de 22 mm de diámetro. Corazón de tamaño normal. Ateromatosis coronaria. Linfonodos mediastínicos de tamaño normal. Superficies pleurales y pericardio sin alteraciones. Árbol traqueo-bronquial principal permeable. Pulmones adecuadamente insuflados, sin imágenes de condensación ni nódulos. Esqueleto torácico sin lesiones.

Impresión:
Leve dilatación aneurismática de la raíz aórtica y de la aorta ascendente proximal. Ateromatosis coronaria.